TC de tórax
Hallazgos: Árbol traqueo-bronquial permeable. No se observa imágenes de condensación. No han aparecido nódulos pulmonares mayores de 5 mm. Corazón de tamaño normal. Grandes vasos mediastínicos de calibre y tamaño normal. No se observa linfonodos aumentados de tamaño. Esqueleto sin lesiones traumáticas ni infiltrativas. Reservorio de quimioterapia pectoral derecho, con catéter cuyo extremo distal se ubica en vena cava superior.
Impresión: Sin evidencias de diseminación torácica.